HALLAZGOS:
Árbol traqueo-bronquial principal permeable. Pulmones sin imágenes de condensación ni nódulos. Superficies pleurales y pericardio sin alteraciones. Disminución del diámetro anteroposterior del tórax (Índice de Haller = 3,3) con compresión parcial del ventrículo derecho, sin desplazamiento significativo desde la línea media. Grandes vasos mediastínicos de trayecto y calibre normales. El tronco de la arteria pulmonar mide 24 mm. No se observan linfonodos mediastínicos aumentados de tamaño. No se observan otras alteraciones a nivel del esqueleto torácico.

IMPRESIÓN:
Pectus excavatum según lo descrito.